Informe de TC de tórax

Hallazgos:
Examen limitado por importante artefacto de movimiento respiratorio. Tráquea y bronquios principales permeables. No se observan imágenes de condensación. No se demostró nódulos pulmonares sospechosos. Nódulo subpleural de 3 mm en lóbulo superior izquierdo (imagen 36) con características de posible linfonodo. Atelectasia pasiva parcial de ambos lóbulos inferiores. No observo masas o adenopatías hiliares ni mediastínicas. Corazón de tamaño normal. Ateromatosis cálcica severa de la aorta torácica, troncos supraaórticos, y arterias coronarias. No se demostró lesiones óseas destructivas en esqueleto torácico.

Impresión:
Sin evidencia de diseminación torácica. Ateromatosis cálcica aortocoronaria acentuada.